Informe de TC de tórax

Hallazgos:
Árbol tráqueo-bronquial principal permeable. No se observa focos de condensación. Nódulo en vidrio esmerilado de 9 mm en el segmento anterior del lóbulo superior izquierdo (imagen 42), Nódulo en vidrio esmerilado de 7 mm en el segmento superior del LID (imagen 63). Nódulo en vidrio esmerilado de 5 mm en el segmento superior del lóbulo inferior izquierdo en posición yuxtacisural, (imagen 78). Otros pequeños nódulos, la mayoría calcificados menores a 3 mm en ambos pulmones. Corazón de tamaño normal. Grandes vasos mediastínicos de calibre y trayecto conservado. Adenopatía paratraqueal superior derecha de 10 mm, aislada. No se observa otros linfonodos hiliares ni mediastínicos aumentados de tamaño. Nódulo tiroideo izquierdo hipodenso de 24 mm. Algunos cambios degenerativos de la columna dorsolumbar.

Impresión:
}Nódulos en vidrio esmerilado, de significado indeterminado. Se sugiere controlar. Adenopatía aislada paratraqueal derecha. Nódulo tiroideo izquierdo.